Informe de TC de tórax
Descripción de hallazgos: Tráquea y bronquios principales permeables. Bronquio cardíaco como variante. Grandes vasos mediastínicos de trayecto y calibre normal. Enfisema centrolobulillar y paraseptal bilateral leve a moderado mayor en las regiones medias y superiores. No se aprecia imágenes de condensación ni nódulos pulmonares sospechosos. Superficies pleurales sin alteraciones ni derrame. No se observa linfonodos mediastínicos aumentados de tamaño. Corazón de tamaño conservado. No hay derrame pericárdico. Espondilosis dorsal. Esqueleto torácico sin lesiones traumáticas ni destructivas.
Impresión: Enfisema pulmonar.